Tomografía computada de tórax
Hallazgos: Árbol traqueo-bronquial principal permeable. Pulmones adecuadamente insuflados, sin imágenes de condensación ni nódulos sospechosos. Finas bandas atelectásicas bibasales. Leve enfisema centrolobulillar bilateral de predominio en lóbulos superiores. Superficies pleurales y pericardio sin alteraciones. Corazón de tamaño normal. Grandes vasos mediastínicos de trayecto y calibre normales. Ateromatosis calcificada aórtica, coronaria y de vasos supraaórticos No se observan linfonodos mediastínicos aumentados de tamaño. Cambios degenerativos a nivel multisegmentario de la columna dorsal. Secuela de fractura en la clavícula izquierda.
Impresión diagnóstica: Leve enfisema pulmonar bilateral. Ateromatosis calcificada aórtica, coronaria y de vasos supraaórticos. Secuela de fractura en clavícula izquierda.